Descripción de hallazgos:
Tráquea permeable hasta su tercio distal. Masa de partes blandas de aspecto neoplásico en la región central del pulmón derecho, que mide 77 x 38 x 53 mm en sus ejes craneo caudal , anteroposterior y transversal respectivamente, con compromiso infiltrativo de la traquea distal, bronquio fuente derecho, bronquio, arteria y vena para el LSD. Estenosis e invasión del bronquio intermedio. Broncograma mucoso en pequeños nódulos adyacentes a la lesión principal descrita. Contenido endobronquial en bronquio del lóbulo inferior derecho. Nódulo de contornos irregulares en el segmento apicoposterior del LSI que mide 15 x 8 x 8 , en sus ejes craneo caudal , anteroposterior y transversal respectivamente. No se observan otros nódulos sospechosos. Opacidades centrolobulillares en vidrio esmerilado en el lóbulo medio y lóbulo inferior derecho. Bandas fibróticas periféricas en el LSD que retraen levemente la superficie pleural ipsilateral adyacente. Leve enfisema de predominio paraseptal. Bula en el segmento basal posterior de 52 x 32 mm. Engrosamiento de la cisura mayor derecha en su aspecto mas craneal. Superficies pleurales sin alteraciones. Corazón de tamaño normal. Leve derrame pericárdico. Grandes vasos mediastínicos de trayecto y calibre normales. No se observan linfonodos mediastínicos aumentados de tamaño. Esqueleto torácico sin lesiones traumáticas ni infiltrativas evidentes.

Impresión diagnóstica:
Masa pulmonar central derecha infiltrativa con signos de invasión mediastínica, traqueal distal, bronquial derecha y estructuras vasculares para el LSD. Nódulo pulmonar izquierdo . Enfisema pulmonar. Vidrio esmerilado centrolobulillar en el pulmón derecho que puede estar el contexto aspiración de contenido hemático.